TOMOGRAFÍA COMPUTADA DE TÓRAX
HALLAZGOS: Árbol tráqueo-bronquial principal permeable. Pulmones sin imágenes de condensación ni nódulos sospechosos. Granuloma calcificado de 3 mm en el segmento apicoposterior del lóbulo superior izquierdo (imagen 85). Leve retículo subpleural y tenue vidrio esmerilado en el aspecto posterior de ambas bases pulmonares, que no desaparece completamente tras la adquisición en prono, siendo algo mayor a izquierda. No se observa panalización ni bronquiectasias. Atelectasias subsegmentarias en lóbulo medio y língula. Superficies pleurales y pericardio sin alteraciones. Grandes vasos mediastínicos de trayecto y calibre normal. Calcificaciones en aorta y tenues en vasos coronarios. Corazón de tamaño normal. No se observa linfonodos mediastínicos aumentados de tamaño. Esqueleto torácico sin lesiones agresivas evidentes. Imagen esclerótica en cuerpo vertebral de T2, con aspecto de un foco enostosis. Nódulo hipodenso tiroideo derecho de 8mm. Quistes hepáticos.
IMPRESIÓN: Leve retículo subpleural y opacidades en vidrio esmerilado, inespecífico. Estos hallazgos podrían estar en contexto de una enfermedad pulmonar intersticial difusa incipiente, sin elementos fibrosis. Ateromatosis aortocoronaria. Nódulo tiroideo derecho.